Tomografía computada de tórax
Hallazgos: La aorta torácica en la raíz aórtica, aorta ascendente, arco aórtico y descendente, junto a sus ramas principales se encuentran permeables, sin imágenes endoluminales sugerentes de trombos ni defectos parietales sugerentes de disección. La arteria pulmonar derecha y sus ramas se encuentran parcialmente opacificadas, en estas condiciones no se identifican imágenes sugerentes de tromboembolismo central. El tronco de la arteria pulmonar mide 28 mm. Relación VD/VI menor a 1. Corazón de tamaño normal. No se observan focos de condensación ni nódulos sólidos de aspecto sospechoso. No se identifica neumotórax. Superficies pleurales y pericardio sin alteraciones. Árbol traqueo-bronquial principal permeable. Lesion osteoblástica bien delimitada de aspecto no agresivo en el sexto arco costal posterior izquierdo, inespecífica. HALLAZGOS: Examen sin evidencias de sindrome aortico agudo.